Tomografía computada de tórax

Hallazgos:
Examen con buena opacificación de la arteria pulmonar y sus ramas. No se observa defectos de línea en el árbol arterial pulmonar compatibles con trombos. Tronco de la arteria pulmonar de calibre normal, mide 26 mm. Cámaras cardíacas de tamaño conservado, con relación VD /VI menor a 1. No se observa linfonodos mediastínicos aumentados de tamaño. Leve derrame pleural derecho. No se observa derrame pericárdico. Ascenso del hemidiafragma derecho. Árbol traqueo-bronquial principal permeable. No se observa focos de condensación ni nódulos sospechosos. Atelectasia de gran parte del lóbulo inferior derecho y atelectasias subsegmentarias basales izquierdas. Esqueleto torácico sin lesiones traumáticas ni destructivas. Sonda enteral con extremo distal en estómago.

Impresión:
Examen sin evidencia de tromboembolismo pulmonar. Leve derrame pleural derecho. Atelectasia parcial del lóbulo inferior derecho.